Informe de TC de tórax

Hallazgos:
Adecuada representación de arteria pulmonar y sus ramas secundarias. No se observan defectos endoluminales compatibles con trombos Grandes vasos mediastínicos de trayecto y calibre normal. Árbol tráqueo-bronquial principal permeable. Pulmones bien insuflados, sin sombras de condensación ni nódulos sospechosos. No se observa derrame pleural. No se observa linfonodos mediastínicos aumentados de tamaño. Corazón de tamaño normal, no hay derrame pericárdico. A nivel del lóbulo hepático derecho se observan tres imagenes focales hipodensas con realce periférico, la mayor de ellas de 15 mm en el segmento IVb.

Impresión:
Examen negativo para Tromboembolismo pulmonar. Imágenes focales hepáticas compatibles con probables implantes secundarios que se sugiere correlacionar con antecedentes y en caso necesario estudiar en forma dirigida.